TC de tórax

Hallazgos:
Tráquea y bronquios principales permeables, hay cambios propios de una lobectomía superior derecha, donde existe escaso gas en el espacio post neumonectomía, conformando una cavidad con algo de líquido, que mide aproximadamente 3.7 cm, no se observa prolilferación de partes blandas en relación al muñón. El tronco de la arteria pulmonar es de calibre normal. Las ramas pulmonares se ven permeables. La aorta torácica es de calibre normal, con moderada calcificación del arco, no observo adenopatías mediastínicas. Corazón de tamaño normal, no hay derrame pericárdico. Existe derrame pleural derecho, laminar, sin realce de las hojas pleurales. Este derrame no era evidente en el estudio previo. En el parénquima pulmonar no observo signos de linfangitis, atelectasias planas en lóbulo inferior izquierdo y língula. Nódulo pulmonar que mide 6 mm, de ubicación subpleural en segmento basal lateral del lóbulo inferior derecho (imagen 99) no calcificado, comparación con estudio previo no es posible, debido a que este no incluye imágenes en ventana pulmonar. No observo otros nódulos pulmonares. El estudio con ventana ósea no demuestra lesiones sospechosas. Las imágenes de abdomen superior, muestran glándulas suprarrenales de aspecto tomográfico normal.

Impresión diagnóstica:
Control de neoplasia broncogénica operada del lóbulo superior derecho, leve cantidad de gas y líquido en el espacio post neumonectomía. Nódulo pulmonar del lóbulo inferior derecho, de aspecto indeterminado. Mínimo derrame pleural derecho.